TOMOGRAFÍA COMPUTADA DE TÓRAX

HALLAZGOS:
Árbol traqueo-bronquial principal permeable. Tejido con densidad de partes blandas de bordes mal definidos en el segmento apical del lóbulo superior derecho, en situación paramediastínica, sin un claro plano de clivaje con el mediastino, con bronquiolectasias en su interior y disminución paulatina de calibre de la rama de la arteria pulmonar para dicho segmento. No se identifica derrame pleural ni pericárdico. Corazón de tamaño normal. La vena yugular interna izquierda presenta disminución de calibre, posiblemente por trombosis crónica. El resto de los grandes vasos mediastínicos permeables, de trayecto y calibre conservado. Catéter con reservorio izquierdo con extremo distal en vena braquiocefálica izquierda. Linfonodos cervicales inferiores derechos de hasta 12 mm y mediastínicos de hasta 13 mm de eje menor en los grupos retrotraqueal, paratraqueales inferiores y subcarinal. Linfonodo calcificado hiliar izquierdo. Pequeño foco esclerótico del cuerpo vertebral de T11, compatible con foco de enostosis. No se observa lesiones óseas destructivas.

IMPRESIÓN:
Lesión de partes blandas en lóbulo superior derecho, pudiera corresponder a tejido fibrocicatricial o ser de origen neoplásico. Adenopatías cervicales y mediastínicas bilaterales.